TC DE TÓRAX
HALLAZGOS: Tronco de arteria pulmonar y ramas principales de calibre conservados. Defecto neto no oclusivo, compatible con tromboembolismo en el segmento anterior de LSD. Pequeños defectos no oclusivos de ramas subsegmentarias en lóbulos inferiores. Corazón de tamaño normal, sin dilatación de VD. Aorta torácica de calibre normal. No hay derrames pleurales ni pericárdico. Tráquea y bronquios principales permeables, pulmones adecuadamente insuflados, sin imágenes de consolidación en especial no observo infartos pulmonares.
IMPRESIÓN: Tromboembolismo pulmonar. Caracterizado por defectos no oclusivos en ramas subsegmentarias, sin evidencias de sobrecarga del VD.